INFORME DE TC DE TÓRAX
DESCRIPCIÓN DE HALLAZGOS: Vía aérea central permeable. Parénquima pulmonar poco insuflado, atelectasia pasiva basal posterior bilateral. No observo foco de condensación, o masas pulmonares. El nódulo que fue descrito en el lóbulo inferior del pulmón izquierdo en estudio previo no tiene representación actual, presuntamente por encontrarse en la zona de pulmón atelectásico. Derrame pleural de leve cuantía bilateral. No observo derrame pericárdico. Corazón levemente aumentado de tamaño, crecimiento de aurícula izquierda. Calcificación parcial de aspecto inferior del anillo valvular mitral. Calcificación aórtica y coronaria, moderada. No observo linfoadenopatías hiliares, ni mediastínicas. Tiroides aumentado de tamaño, de aspecto nodular, con componente intratorácico en la región paratraqueal derecha. Calcificación de los troncos supraaórticos. Cambios degenerativos multisegmentarios de la columna dorsal.
IMPRESIÓN DIAGNÓSTICA: Mínimo derrame pleural bilateral. Atelectasia pasiva bibasal. Ateromatosis cálcica aortocoronaria. Cardiomegalia, crecimiento de aurícula izquierda. Bocio nodular, parcialmente intratorácico.